Descripción de hallazgos: Tráquea y bronquios principales permeables, con discreto engrosamiento de las paredes bronquiales. Atelectasias subsegmentarias basales derechas, sin cambios. Cambios post actinicos en los lóbulos inferiores. Superficies pleural y pericardio sin alteraciones. Corazón y grandes vasos mediastínicos de trayecto y calibre conservados. Catéter con reservorio en pared torácica izqueirda, con extremo distal en vena innominada. No se observan linfonodos mediastínicos aumentados de tamaño. Ascenso gástrico, con anastomosis gastroesofágica amplia, sin cambios. Cambios degenerativos en columna dorsal.
Impresión diagnóstica: Examen sin evidencias de diseminación intratorácica. Secuelas postactínicas en ambos lóbulos inferiores. Cambios post quirúrgicos con ascenso gástrico, sin cambios. .